Informe de TC de tórax

Descripción de hallazgos:
Examen técnicamente adecuado, con buena opacificación de la arteria pulmonar y sus ramas. No se observan defectos de llene en el árbol arterial pulmonar compatibles con trombos. Tronco de la arteria pulmonar de 21 mm de diámetro. Cámaras cardiacas de tamaño conservado, con relación VD/VI < 1. Grandes vasos mediastínicos de calibre y trayecto normales. No se observan adenopatías mediastínicas. Pericardio sin alteraciones. No se observa derrame pleural Árbol traqueo-bronquial principal permeable. Bronquiectasias cilíndricas en segmentos basales de lóbulos inferiores. No se observan imágenes de condensación ni nódulos sospechosos. Tenues opacidades lineales subpleurales de predominio a derecha, inespecíficas. Blandas atelectásicas en bases pulmonares. Esqueleto torácico sin lesiones infiltrativas ni destructivas.

Impresión:
Examen sin evidencias de tromboembolismo pulmonar.